TC DE TÓRAX
DESCRIPCIÓN DE HALLAZGOS: Arbol tráqueo bronquial principal permeable. Adecuada opacificación de arteria pulmonar y sus ramas, el tronco de la arteria pulmonar alcanza un calibre de 2.5 cm. En relación a examen previo han desaparecido los trombos de la arteria pulmonar y sus ramas principales. La aorta torácica de calibre normal con placas de ateroma parietales calcificadas a nivel de cayado y aorta descendente. Pulmones bien insuflados, no presenta variaciones significativas el moderado enfisema pulmonar y signos de fibrosis intersticial en la periferia de ambos lóbulos inferiores. La masa del lóbulo inferior derecho en el segmento basal posterior no presenta variaciones significativas respecto a examen previo, midiendo actualmente 2.8 cm. La adenopatía descrita en el hilio pulmonar derecho no presenta variaciones significativas respecto a examen previo, mide 18 mm. de diámetro. No se observa linfonodos mayores a 10 mm. en mediastino. Corazón de tamaño normal. No se observa derrame pericárdico. No observo derrame pleural.
IMPRESIÓN: Examen sin evidencias de tromboembolismo pulmonar. Lesión primaria del lóbulo inferior derecho sin cambios significativos respecto a examen previo. Enfisema pulmonar asociado a signos de fibrosis estables.